Tomografía computada de tórax
Descripción de hallazgos: Adecuado contraste de la arteria pulmonar y sus ramas, no se observaron defectos de llenado compatibles con trombos. Tronco de la arteria pulmonar de calibre normal. Corazón de tamaño normal, no se observa derrame pericárdico. Aorta torácica permeable y de calibre normal. Tiroides aumentada de tamaño, con densas calcificaciones en el lóbulo derecho. No se observaron adenopatías ni derrame pleural. Vía aérea principal permeable. Tenue vidrio esmerilado parcheado pulmonar bilateral en todos los lóbulos, sin gradiente craneocaudal. No se observa focos de condensación ni nódulos de carácter sospechoso. No se identificaron lesiones óseas de carácter agresivo. Disminución difusa de la densidad hepática, compatible con esteatosis.
Impresión diagnóstica: Sin evidencias de tromboembolismo pulmonar. Bocio nodular. Vidrio esmerilado bilateral, inespecífico, pudiera ser de origen inflamatorio.